Tomografía computada de tórax

Descripción de hallazgos:
Tráquea y bronquios permeables, de calibre normal. Leve derrame pleural bilateral asociado a condensación atelectásica en lóbulos inferiores. Opacidades en vidrio esmerilado bilaterales de distribución preferentemente peribronquial mayor en los lóbulos superiores. Discreto engrosamiento septal. Grandes vasos de trayecto y calibre conservado. No se observan evidentes defectos de llene en el territorio vascular pulmonar con este examen no angiográfico. El tronco de la arteria pulmonar principal es de calibre normal, mide 27 mm. Corazón de tamaño normal. Pericardio sin alteraciones. Linfonodos hiliares y mediastínicos normales.

Impresión:
Leve derrame pleural bilateral. Opacidades en vidrio esmerilado inespecíficas en ambos pulmones, puede corresponder a una respuesta inespecífica pulmonar. Un proceso infeccioso parece menos probable.